Tomografía computada de tórax

Hallazgos:
Se obtiene contraste adecuado de la arteria pulmonar y sus ramas. No se observa defecto de llene sugerentes de trombos. El tronco de la arteria pulmonar mide 2,8 cm. (rango normal). Cámaras cardiacas de tamaño normal. Relación ventrículo derecho / ventrículo izquierdo menor a 1. No se observa foco de condensación. No se observa derrame pleural. En el segmento superior del lóbulo inferior izquierdo se observa un nódulo adosado a la cisura pleural de aproximadamente 5 mm. de diámetro.